Hallazgos:
Examen técnicamente adecuado, con buena opacificación de la arteria pulmonar y sus ramas. No se observan defectos de llene en el árbol arterial pulmonar compatibles con trombos. Tronco de la arteria pulmonar de 31 mm de diámetro. Cámaras cardiacas izquierdas aumentadas de tamaño, con relación VD/VI < 1. Grandes vasos mediastínicos sin alteraciones. No se observan linfonodos mediastínicos mayores de 10mm. Derrame pleural laminar bilateral. Pericardio sin alteraciones. Árbol traqueo-bronquial principal permeable. Pulmones parcialmente insuflados con pequeñas bandas atelectásicas bibasales. Signos de congestión pulmonar caracterizados por engrosamiento del intersticio de predominio central perihiliar y peribroncovascular, engrosamiento cisural bilateral mayor a derecha y tenues opacidades en vidrio esmerilado en segmentos basales posteriores. No se observan imágenes de condensación ni nódulos mayores de 4 mm. Esqueleto torácico sin lesiones traumáticas ni infiltrativas evidentes.

Impresión diagnóstica:
Examen sin evidencias de tromboembolismo pulmonar. Cardiomegalia. Dilatación del tronco de la arteria pulmonar. Signos de congestión pulmonar.